INFORME DE TC DE TÓRAX
HALLAZGOS: Vía aérea principal permeable. Opacidades pulmonares en vidrio esmerilado peribronco vasculares de predominio central en lóbulo superior y en menor medida, en los lóbulos inferiores y lóbulo medio. Engrosamiento septal y del intersticio axial bilateral. Leve derrame pleural bilateral. Adecuada opacificación de arteria pulmonar y ramas principales, sin defectos de llene sugerentes de trombos en ramas principales. Tronco de la arteria pulmonar mide 29 mm. Corazón aumentado de tamaño, con crecimiento de las cavidades derechas y relación VD-VI mayor a 1. Extensas calcificaciones en arterias coronarias. Signos de re-vascularización miocárdica. Linfonodos mediastínicos paratraqueales superiores e inferiores bilaterales, prevasculares, subaórticos, subcarinales, hiliares bilaterales y supraclaviculares bilaterales aumentados de tamaño hasta 16 mm. Pequeña hernia diafragmática posterior bilateral con contenido adiposo. Alambres de esternotomía continuos y electrodos epicárdicos.
IMPRESIÓN DIAGNÓSTICA: Examen sin evidencias de tromboembolía pulmonar. Cardiomegalia, con crecimiento de las cavidades derechas. Signos de edema intersticial pulmonar. Ateromatosis cálcica aórtica, de troncos supraaórticos y de arterias coronarias. Linfonodos supraclaviculares, mediastínicos e hiliares bilaterales aumentados de tamaño.